TC DE TÓRAX

HALLAZGOS:
Árbol traqueobronquial principal permeable. No se observa foco de condensación. Nódulos calcificados en segmento apical del LSD y en língula, sin cambios, benignos. No se observa nódulos pulmonares sospechosos. Opacidades reticulares subpleurales derechas, asociadas a algunas bronquiectasias y bronquioloectasias por tracción, en relación a osteofitos de vertebras dorsales medios. Superficies pleurales y pericárdica sin alteraciones. No se observa derrame pleural. Grandes vasos mediastínicos de trayecto conservado. El tronco de la arteria pulmonar mide 30mm. Corazón de tamaño normal. Ganglios hiliares y mediastínicos no presentan variaciones. Persiste hernia hiatal por deslizamiento, sin mayores cambios. Adenopatía axilar izquierda, que ha disminuido levemente su tamaño, midiendo actualmente 18mm. Esqueleto óseo sin lesiones traumáticas ni de aspecto sustitutivo.

IMPRESIÓN:
Adenopatías hiliares y axilares que han disminuido su tamaño. Hernia hiatal sin cambios.